Hallazgos: Adecuada opacificación de la arteria pulmonar y sus ramas. No se observan defectos de llene en el árbol arterial pulmonar sugerentes de trombos. Tronco de la arteria pulmonar de 21 mm de diámetro. Aorta permeable y de calibre normal. Corazón de tamaño normal, con relación VD/VI menor a 1. No se observan linfonodos mediastínicos aumentados de tamaño. Árbol traqueo-bronquial principal permeable. Pulmones adecuadamente insuflados, sin imágenes de condensación. No se observa derrame pleural ni neumotórax. Pequeñas imágenes nodulares pleurales focales en lóbulos inferiores, inespecíficas.
Impresión: Examen sin evidencias de tromboembolismo pulmonar.